TC de tórax

Hallazgos:
Tráquea y bronquios permeables, de calibre normal. Moderado a severo enfisema centrolobulillar y paraseptal mayor en la mitad superior de ambos pulmones con bulas de hasta 6.3 cm. Leve derrame pleural bilateral. Condensación en el lóbulo inferior derecho, en los segmentos posteriores. Patrón reticular bilateral de predominio periférico en la mitad inferior de ambos pulmones con bronquiectasias por tracción. Aumento de intensidad en vidrio esmerilado subpleural basal posterior izquierdo. La aorta ascendente mide 34 mm y la aorta descendente 32 mm. Placas calcificadas en aorta y arterias coronarias. El tronco de la arteria pulmonar principal mide 22 mm, la arteria pulmonar derecha mide 28 mm y la izquierda 27 mm. Corazón de tamaño normal. Pericardio sin alteraciones. Linfonodos mediastínicos paratraqueales aumentados de tamaño de hasta 14 mm. Linfonodos axilares aumentados de tamaño hasta 15 mm. Bazo aumentado de tamaño, mide 12,6 cm. Disminución difusa de la densidad mineral ósea.

Impresión:
Moderado a severo enfisema pulmonar. Enfermedad pulmonar intersticial con signos de fibrosis. Leve derrame pleural bilateral. Condensación en el lóbulo inferior derecho que puede corresponder a un compromiso infeccioso. Adenopatías mediastínicas, axilares y esplenomegalia, lo que puede estar en el contexto de una enfermedad linfo proliferativa. Ateroesclerosis aórtica y de arterias coronarias.